Hallazgos: Leve artefacto de movimiento, que disminuye la calidad del examen. Adecuado contraste de arteria pulmonar y sus ramas principales. No se observa defectos de llene sugerentes de trombos. El tronco de la arteria pulmonar es de calibre normal, mide 26 mm. Cámaras cardiacas de tamaño conservado, con una relación ventrículo derecho/ventrículo izquierdo menor de 1. Aorta permeable y de calibre normal, con algunas placas de ateromas parietales parcialmente calcificadas. No se observa linfonodos mediastínicos aumentados de tamaño. Pequeño foco de condensación periférico en el lóbulo inferior izquierdo. Atelectasias subsegmentarias en bases pulmonares. Imagen quística pulmonar de 11 mm en el segmento superior del lóbulo inferior derecho y otra similar de 9 mm en el segmento lingular inferior. No se observa derrame pleural ni neumotórax. Ascenso del fondo y parte del cuerpo gástrico al hemitórax derecho a través del hiato esofágico.
Impresión diagnóstica: Examen sin evidencias de tromboembolismo pulmonar. Ateromatosis aórtica. Hernia hiatal por deslizamiento con fondo y parte del cuerpo gástrico en hemitórax derecho.